TC DE TÓRAX

DESCRIPCIÓN DE HALLAZGOS:
Árbol tráqueo-bronquial principal permeable. Grandes vasos mediastínicos de trayecto y calibre normal. Aorta ascendente mide 29 mm, descendente 25mm y arteria pulmonar 26 mm. Pulmones bien insuflados, sin imágenes de condensación ni nódulos. No se observan las opacidades irregulares del segmento superior del LII descritas en examen anterior. No se observa derrame pleural. En relación a quinto arco costal izquierdo y derecho, se observan nodulaciones de partes blandas en relación a focos de osteolisis de arcos costales nombrados, que no se observaban en examen previo, compatibles con las nodulaciones descritas en radiografía de tórax contemporánea. Múltiples focos de fractura y osteolisis que comprometen vértebras dorsales superiores e inferiores, clavículas, esternón y numerosas costillas de manera bilateral con nuevos foco de fractura en 4° y 6° arco costal izquierdo. No se observa linfonodos mediastínicos aumentados de tamaño. Corazón de tamaño normal.

IMPRESIÓN DIAGNÓSTICA:
Extenso compromiso óseo, con osteolisis y fracturas de mayor cuantía que en examen previo. Importante componente de partes blandas en relación a quintos arcos costales anteriores bilateral. Ateromatosis aórtica del cayado y coronaria